INFORME DE TC DE TÓRAX
HALLAZGOS: En el parénquima persisten las imágenes del compromiso intersticial caracterizado por áreas de aumento de densidad en vidrio esmerilado de distribución parchada, retículo intralobulillar de distribución central y periférica, asociado a bronquiolectasias por tracción. No se observan nódulos ni focos de consolidación pulmonar. Superficies pleurales normales. Corazón de tamaño normal. Grandes vasos de configuración y calibre conservado. Linfonodos mediastínicos sin alteración.
IMPRESIÓN: Enfermedad pulmonar intersticial sin características de UIP y sin cambios al comparar con estudio previo.